HALLAZGOS: Árbol traqueo-bronquial principal permeable. Pulmones sin imágenes de condensación. Nódulos pulmonares sólidos bilaterales conocidos presentan aumento de tamaño (imágenes 63, 103, 137, 148). A modo de ejemplo, el nódulo del segmento superior del lóbulo inferior derecho actualmente mide 7 mm (antes 5 mm) y el nódulo intercisural izquierdo mide 17 mm y medía 13 mm Trazas de enfisema pulmonar centroacinar. No se identifica derrame pleural ni pericardico. Aurícula derecha aumentada de tamaño. Grandes vasos mediastínicos de trayecto y calibre normales. Aparición de adenopatías paratraqueales superiores e inferiores derechas y subcarinales hasta 19 mm. Adenopatías hiliares izquierdas y de la cadena mamaria derecha de mayor tamaño, estas últimas constituyendo un conglomerado que se acompaña de compromiso lítico y blástico del cuerpo del esternón, ya presente en estudio previo.
IMPRESIÓN: Signos de progresión de enfermedad neoplásica secundaria caracterizados por aumento tamaño de los nódulos pulmonares y de las adenopatías hiliares izquierdas y de la cadena mamaria interna derecha y aparición de adenopatías mediastínicas.